Hallazgos:
Vía aérea principal permeable. Han aparecido focos de vidrio esmerilado con pequeñas áreas condensantes en los lóbulos superiores, y en menor medida en lóbulo medio, con distribución predominantemente periférica. Atelectasia parcial de los lóbulos inferiores y del segmento posterior del lóbulo superior derecho. Bandas atelectásicas lingulares y en el lóbulo medio. No se observan nódulos sospechosos. Moderado derrame pleural bilateral, de densidad líquida y sin signos de loculación. Grandes vasos mediastínicos permeables, de calibre normal. Catéter yugular derecho con extremo distal en vena cava superior, sin cambios. Corazón de tamaño normal. No se observa derrame pericárdico. No se identifican linfonodos mayores de 10 mm. Aumento de tamaño de linfonodo paracardíaco derecho, actualmente mide 6 mm, inespecífico. Se ha retirado la sonda enteral. Resto del estudio sin cambios significativos que consignar.

Impresión:
Aparición de focos de vidrio esmerilado y condensación bilaterales, compatibles con neumonía multifocal. Moderado derrame pleural bilateral que determina atelectasias pasivas de mayor extensión en lóbulos inferiores. Resto sin cambios.